Hallazgos: Árbol tráqueo bronquial principal permeable. Grandes vasos mediastínicos de trayecto y calibre conservado. Ateromatosis cálcica aórtica. Pulmones adecuadamente insuflados sin imágenes de condensación. Exostosis a nivel de la unión costo esternal izquierda compatible con opacidad nodular visto en radiografía. Pequeña banda atelectásica a nivel del lóbulo inferior izquierdo. Nódulo pulmonar sólido de 5 mm en el segmento anterior del lóbulo superior derecho. Granuloma parcialmente calcificado de 5 mm en el segmento apical del LSD. Placa pleural calcificada aislada nivel del lóbulo inferior derecho. No se observan linfonodos mediastínicos aumentados de tamaño. Linfonodos axilares prominentes. Corazón de tamaño normal. No se observa derrame pericárdico.
Impresión: La opacidad nodular visible en radiografía corresponde a la unión condroesternal izquierda. Granuloma parcialmente calcificado en el LSD. Pequeño nódulo pulmonar derecho de naturaleza indeterminada, posiblemente benigno. .